Tomografía computada de tórax
Hallazgos: Árbol tráqueo-bronquial principal permeable. Grandes vasos mediastínicos de trayecto y calibre normal. Pulmones bien insuflados, sin imágenes de condensación ni nódulos. No se observa derrame pleural. No se observa linfonodos mediastínicos aumentados de tamaño. Corazón de tamaño normal. En cortes abdominales altos destaca colelitiasis y pequeña lesion focal en lóbulo hepatico derecho.
Impresión: Examen sin hallazgos patológicos. Colelitiasis.